Informe de TC de tórax

Descripción de hallazgos:
Árbol traqueo bronquial principal permeable. La lesión del LSD y el nódulo del lóbulo superior izquierdo, no presentan variación respecto a examen previo. Este último mide 20 x 15 mm. Nodulo de 6 mm en el segmento medial del lobulo medio (sin variacion con respecto a control previo) Enfisema pulmonar. Ateromatosis aórtica y de tronco supra aórtico con estenosis leve del origen de carótida común y vertebral izquierdas. Corazón de tamaño normal. Derrame pericárdico leve,

Impresión:
Reservorio para quimioterapia en pared torácica superior izquierda, extremo distal de catéter en vena cava superior. No se observa derrame pleural. IR: Control de neoplasia pulmonar, sin variacion significativa, en comparación a examen previo.